Tomografía computada de tórax

Hallazgos:
Árbol traqueo-bronquial principal permeable. Ha aparecido un nódulo solido en el segmento ápico-posterior del lóbulo superior izquierdo, de 4 mm (imagen 36). No se observan imágenes de condensación. Superficies pleurales y pericárdicas sin alteraciones. Corazón de tamaño normal. Grandes vasos mediastínicos de trayecto y calibre conservados. No se observan linfonodos mediastínicos mayores a 10 mm. Esqueleto torácico sin lesiones traumáticas ni infiltrativas evidentes. Espondilosis y osteocondrosis dorsal.

Impresión:
Pequeño nódulo pulmonar solido en segmento ápico-posterior izquierdo, no visible en tomografía 2014, de aspecto inespecífico.